INFORME DE TC DE TÓRAX
DESCRIPCIÓN DE HALLAZGOS: Árbol tráqueo-bronquial principal permeable. Grandes vasos mediastínicos de trayecto y calibre normal. Placas de ateroma de la pared aórtica, algunas de ellas calcificadas. Corazón de tamaño normal, sin derrame pericárdico. Pulmones bien insuflados, sin imágenes de condensación. Tenue imágenes de enfisema centrolobulillar visible en los lóbulos superiores. Nódulo calcificado de 6 mm. No se observa derrame pleural. No se observa linfonodos mediastínicos aumentados de tamaño. Reservorio de quimioterapia en la pared torácica anterior izquierda cuyo catéter presenta extremo distal en vena innominada ipsilateral, sin colecciones adyacentes. Tiroides de aspecto heterogéneo con nódulos en su espesor, el mayor de ellos de 23 mm a derecha.
IMPRESIÓN: Enfisema pulmonar. Ateromatosis aórtica. Nódulos tiroideos.